Hallazgos:
Aorta de calibre conservado, sin imágenes sugerentes de hematoma intramural, disección ni alteración de la integridad de la pared de la aorta. Placas de ateroma calcificadas en arco aórtico y en el origen de la subclavia derecha. Vasos supraaórticos de trayecto y calibre conservado. La carótida común izquierda se origina el tronco braquiocefálico (variante anatómica). Tronco de la arteria pulmonar mide 21 mm de diámetro. Corazón de tamaño aumentado, con calcificación del plano valvular aórtico y de arterias coronarias. Pequeña cantidad de líquido pericárdico. No se observan linfonodos hiliares ni mediastínicos aumentado de tamaño. No se aprecia derrame pleural ni neumotórax. Tráquea y bronquios principales permeables. No se observa imágenes de condensación ni nódulos mayores de 5 mm. Atelectasias subsegmentarias bibasales. Opacidades reticulares subpleurales bilaterales de predominio basal y engrosamiento septal liso bibasal de predominio derecho. Fractura por acuñamiento de T10. Hernia hiatal.

Impresión diagnóstica:
Examen sin evidencia de lesión aórtica aguda. Corazón aumentado de tamaño. Ateromatosis coronaria aórtica.